TC de tórax

Antecedentes clínicos de Ca de colon. Se dispone tomografía computada previa del 31 de enero del 2019 para comparar. Hallazgos. Tráquea y bronquios principales de calibre normal, permeables. Discretos tapones mucosos bronquiolares bilaterales. Incremento de tamaño y de volumen del nódulo pulmonar en segmento superior del lóbulo inferior derecho. Mide 6 mm en la actualidad, que corresponde a un volumen de 0,189 ml siendo previamente de 5 mm y con un volumen correspondiente de 0,099ml (imagen 125). No se han agregado otras lesiones nodulares pulmonares. Persisten pequeño nódulo intrapulmonares y sub cisurales bilaterales que probablemente correspondan a linfonodos, sin cambios. Engrosamiento pleuroparenquimatoso en ambos lóbulos superiores y opacidad mal definida lóbulo superior derecho sin variación. Trazas de enfisema pulmonar centrolobulillar en ambos lóbulos superiores. No se identifican áreas de condensación. No se observa derrame pleural. Corazón de tamaño normal. Arteria pulmonar de calibre conservado. Aorta de calibre y trayecto normal, con pequeñas placas de ateroma calcificadas en cayado. Calcificaciones de origen de arteria subclavia izquierda no obstructiva. Catéter de quimioterapia yugular derecho con extremo distal en vena cava superior. No se identifican adenopatías en mediastino. No se han agregado lesiones óseas.

Impresión:
Significativo incremento de volumen del nódulo pulmonar en el lóbulo inferior derecho respecto del control previo. Resto sin cambios.